Informe de TC de tórax

Descripción de hallazgos:
Árbol traqueo-bronquial principal permeable. Nódulo en vidrio esmerilado peribronquiolar de 5 mm en el segmento ápico-posterior del LSI (imagen 79/320). Nódulo sólido de 8 mm (imagen 238) en el segmento basal lateral del LII. No se observa imágenes de condensación ni derrame pleural. Superficies pleurales y pericardio sin alteraciones. Corazón de tamaño normal. Calcificaciones en arterias coronarias. Grandes vasos mediastínicos de trayecto y calibre normales. Leve dilatación de arterias bronquiales desde arco aórtico distal y aorta descendente proximal hasta 2,4 mm. No se observa linfonodos mediastínicos aumentados de tamaño. Esqueleto torácico sin lesiones traumáticas ni infiltrativas evidentes. Nódulo hipodenso en el lóbulo tiroideo izquierdo de 6 mm.

Impresión:
Nódulos pulmonares izquierdos, uno de ellos subsólido, de naturaleza indeterminada. Leve dilatación de arterias bronquiales. Pequeño nódulo tiroideo izquierdo.